TC de tórax
Descripción de hallazgos: Arteria pulmonar y sus ramas lobares y segmentarias permeables, de calibre y trayecto conservados, sin imágenes intraluminales sugerentes de trombos. Aorta de trayecto y calibre normales con algunas placas pequenas de ateromatosis calcica. Cavidades cardíacas de características habituales. No observo linfonodos mediastinicos aumentados de tamaño. Tráquea y bronquios principales permeables. Sutura metálica de estereotomía. En la vesicula biliar se observa un calculo.
Impresión: Examen sin signos actuales de TEP hasta ramas segmentarias. Ateromatosis calcica aortica Colelitiasis.